Hallazgos: Árbol traqueo-bronquial principal permeable. No se observa imágenes de condensación ni nódulos pulmonares sospechosos. Superficies pleurales y pericardio sin alteraciones. Corazón de tamaño normal, con dilatación del VI. Calcificaciones en arterias coronarias. La aorta ascendente es de calibre y trayecto normales, sin calcificaciones. El tronco arteria pulmonar mide 26 mm. La tabla interna del esternón se encuentra a 30 mm de la aorta ascendente y a 11 mm del VD. No se identifica linfonodos mediastínicos mayores a 10 mm. No se observa lesiones óseas infiltrativas ni destructivas.
Impresión: Signos de dilatación del VI. Ateromatosis coronaria.